Hallazgos:
Árbol tráqueo bronquial principal permeable. Estructuras vasculares mediastínicas sin alteraciones, salvo algunas placas calcificadas en las paredes aórticas. No se observa linfonodos mediastínicos aumentados de tamaño. Calcificaciones en arterias coronarias. Cámaras cardiacas de tamaño normal. Nódulos calcificados de aspecto benigno en el vértice del lóbulo superior derecho. Banda atelectásica en el segmento basal antero medial del lóbulo inferior izquierdo. Pequeño nódulo calcificado de 3 mm de diámetro en el segmento superior del lóbulo inferior derecho, sin cambios con respecto a examen previo.

Impresión:
Sin evidencias de diseminación intra torácica de su enfermedad de base.